DESCRIPCIÓN DE HALLAZGOS:
Árbol traqueo-bronquial principal permeable. Leve neumotórax izquierdo, asociado a leve derrame pleural hipodenso y a condensación y atelectasia parcial del lóbulo inferior. Pequeño foco de condensación periférico lingular. Fenómenos atelectásicos en lóbulo medio y lóbulo inferior derecho. Tenues opacidades en vidrio esmerilado en la periferia del lóbulo superior izquierdo. Mínimo derrame pleural derecho. Corazón de tamaño normal. No se observa derrame pericárdico. Grandes vasos mediastínicos de trayecto y calibre normales, con placas de ateroma aórticas y en troncos supraaórticos. No se observan linfonodos mediastínicos aumentados de tamaño. Fracturas desde el 3° al 10° arcos costales izquierdos no desplazadas, de las cuales las del 6° y 7° arco son dobles. Mínimo enfisema en músculos intercostales izquierdos.

IMPRESIÓN DIAGNÓSTICA:
Leve hidroneumotórax izquierdo. Pequeño foco de condensación lingular y condensación y atelectasia parcial del lóbulo inferior izquierdo, que pudieran corresponder a focos de contusión pulmonar. Fracturas costales múltiples izquierdas, dos de ellas dobles, según lo descrito. Derrame pleural laminar derecho. Ateromatosis cálcica aórtica y de troncos supraaórticos.